TC DE TÓRAX

HALLAZGOS:
Tráquea y bronquios permeables, de calibre normal. Parénquima pulmonar de estructura conservada, sin focos de condensación ni nódulos mayores de 3 mm. Superficies pleurales normales. Grandes vasos de trayecto y calibre normal. Corazón de tamaño normal. Linfonodos hiliares y mediastínicos sin alteraciones. Granuloma calcificado en la axila izquierda.

IMPRESIÓN:
Examen sin hallazgos significativos.